Informe de TC de tórax

Hallazgos:
Tráquea y vía aérea central permeables, de calibre normales. Pulmones poco insuflados, con gruesas bandas atelectásicas en ambos lóbulos inferiores, lóbulo medio y língula, se corresponden con imágenes de atelectasias visibles en estudios previos aunque son más acentuadas en la actualidad. No observo nódulos pulmonares o imágenes cavitadas. Aorta torácica de calibre normal. Escasas calcificaciones de aorta ascendente y de arterias coronales. Corazón de tamaño conservado. Arteria pulmonar prominente, mide 30 mm. Escasos ganglios mediastínicos calcificados subcarinales. No observo adenopatías sospechosas. Fracturas costales consolidadas de arcos anteriores e inferiores a derecha.

Impresión:
Acentuada atelectasia multisegmentaria, bilaterales. Ateromatosis aorto-coronaria. Signos sugerentes de hipertensión pulmonar.